Informe de TC de tórax

Hallazgos:
Aorta torácica de calibre conservado en todos sus segmentos. Ateromatosis aórtica. Medidas de la aorta: Segmento Medida (mm) Anillo valvular aórtico 24 x 22 Porción sinusal 27 x 27 x 26 Unión sino-tubular 24 x 23 Aorta ascendente 26 x 26 Arco aórtico transverso 27 x 27 Istmo 20 x 21 Aorta descendente 23 x 24 Aorta a la altura del tronco celíaco 19 x 23 Aorta a la altura de las arterias renales 17 x 17 Aorta infrarrenal 17 x 17 Tronco de la arteria pulmonar de 27 mm de diámetro. Corazón de tamaño normal. Linfonodos cervicales inferiores aumentados de tamaño de hasta 15mm de diámetro menor. Pericardio sin alteraciones. Tráquea y bronquios principales permeables. Opacidades reticulares subpleurales, de predominio en el lóbulo medio. Múltiples nódulos pulmonares subsólidos bilaterales de hasta 7.5mm. Esqueleto torácico sin lesiones. Hernia hiatal.

Impresión diagnóstica:
Examen sin evidencias de síndrome aórtico agudo. Linfonodos cervicales inferiores aumentados de tamaño. Nódulos pulmonares subsólidos bilaterales de aspecto indeterminado. Ateromatosis aórtica. Hernia hiatal.